Tomografía computada de tórax
Hallazgos: Árbol traqueobronquial principal permeable. Pulmones adecuadamente insuflados, sin imágenes de condensación ni nódulos. Superficies pleurales y pericárdicas sin alteraciones. Grandes vasos mediastínicos sin alteraciones. Linfonodos mediastínicos de tamaño normal. Corazón de tamaño normal. Esqueleto torácico sin lesiones.
Impresión: Examen sin hallazgos de significado patológico.